Informe de TC de tórax

Descripción de hallazgos:
Insuflación pulmonar adecuada. No se observa focos de condensación. El árbol traqueo bronquial principal se observa permeable. Las estructuras vasculares mediastínicas no presentan alteraciones. No se observa linfonodos mediastínicos sin alteraciones Pequeña hernia diafragmática posterior izquierda.